Informe de TC de tórax
Hallazgos: Aorta torácica de calibre normal, mide 2,9 cm en la aorta ascendente de 2,2 cm del arco y 2 cm en la aorta descendente, no presenta alteraciones parietales, en particular no se observa engrosamiento que sugiera vasculitis ni tampoco cambios ateromatosos. Tronco arteriales supra aórticos de calibre normal y sin engrosamiento parietal. En cortes abdominales llama la atención disminución de calibre de la aorta a 8 mm, y presencia de placas ateromatosas de predominio calcificadas en sus paredes, además de la ya conocida oclusión por material hipodenso de la arteria mesentérica superior. Arteria pulmonar de calibre normal, permeable. Vena cava superior permeable. Corazón de tamaño normal, no hay alteraciones peri cárdicas. Tráquea y bronquio principales permeables. No observo alteraciones del parénquima pulmonar. Nodulos del lóbulo tiroideo izquierdo, uno de 15 y otro 7 mm.
Impresión diagnóstica: Sin evidencias de vasculitis. Aorta torácica y tronco supra aórticos de aspecto normal. Los cambios descritos a nivel de la aorta abdominal son sugerentes de daño vascular actínico. Nódulos del lódulo tiroideo izquierdo, se sugiere caracterizar con ultra sonido.